Tomografía computada de tórax
Hallazgos: Tráquea permeable. Ocupación completa del bronquio para el lóbulo inferior derecho por contenido hipodenso, compatible con secreciones. Condensación lobar inferior derecha, hipodensa con respecto al resto del parénquima, sin imágenes cavitadas en su espesor. Atelectasia parcial del lóbulo medio y lóbulo inferior izquierdo. Opacidad nodular de contornos mal definidos, bordes espiculados y cavitado en el segmento anterior del lóbulo superior izquierdo que mide aproximadamente 12 mm. Leve derrame pleural derecho. No se observa neumotórax. Grandes vasos mediastínicos de calibre conservado y permeables. Corazón levemente aumentado de tamaño. Linfonodos mediastinicos prevasculares, paratraqueales superiores e inferiores bilaterales e hiliares derechos de hasta 14 mm. Sonda enteral con extremo infradiafragmático. Neumoperitoneo.
Impresión: Condensación lobar inferior derecha, con signos de ocupación bronquial. Atelectasia parcial de lóbulo medio y lóbulo inferior izquierdo. Pequeño nódulo pulmonar izquierdo cavitado. Leve derrame pleural derecho. Adenopatías mediastínicas e hiliares derechas. Leve cardiomegalia. Neumoperitoneo.